Informe de TC de tórax

Hallazgos:
Árbol traqueo-bronquial principal permeable. No se observa imágenes de condensación ni nódulos sospechosos. Engrosamiento septal liso bilateral, asociado a algunas opacidades mal definidas en vidrio esmerilado. Atelectasia del lóbulo medio y de lóbulos inferiores. Derrame pleural bilateral, de leve cuantía. Pericardio sin alteraciones. Corazón de tamaño normal. Grandes vasos mediastínicos de trayecto y calibre normales. No se observa linfonodos mediastínicos aumentados de tamaño. Catéter percutáneo derecho, con extremo en vena cava superior. Sonda enteral con extremo en el antro gástrico. Esqueleto torácico sin lesiones traumáticas ni infiltrativas evidentes.

Impresión:
Signos de edema pulmonar. Atelectasia del lóbulo medio y lóbulos inferiores. Derrame pleural leve bilateral.